TC de tórax
Descripción de hallazgos: Traquea y bronquios principales permeables, de calibre conservado. Nódulos pulmonares de mayor tamaño que en estudio previo, por ejemplo, un nódulo del segmento apicosposterior del LSI que medía 15 mm actualmente mide 18 mm. Otro del LSD que medía 20 mm actualmente mide 24 mm. y un nódulo basal izquierdo de 27 mm, mide 33 mm Grandes vasos mediastínicos de calibre conservado. La arteria pulmonar mide 24 mm, la aorta ascendente 28 mm y la descendente 26 mm. Adenopatía aislada periesofágica. Pleura y pericardio sin alteraciones. Corazón de tamaño normal. Estructura ósea conservada.
Impresión: Control nódulos pulmonares, de mayor tamaño que examen previo.